Informe de TC de tórax

Hallazgos:
Árbol traqueo-bronquial principal permeable. Cánula de traqueostomía bien situada. Colección líquida con burbujas de gas adyacente al trayecto de la cánula de traqueostomía en la región cervical baja. Áreas de engrosamiento septal y engrosamiento del intersticio peribroncovascular, asociadas a micromódulos de distribución perilinfatica, mayor en el LSD, con aspecto de linfangitis carcinomatosa. Extenso derrame pleural bilateral, mayor a izquierda, asociado a atelectasia del LII. Se observan áreas de engrosamiento de la pleura parietal izquierda. La distribución del derrame izquierdo sugiere encapsulamiento. Corazón de tamaño normal. Leve derrame pericárdico. Grandes vasos mediastínicos de trayecto y calibre normales. Ateromatosis cálcica aórtica. Adenopatías paraaórticas y periesofágicas de hasta 11 mm. Esqueleto torácico sin alteraciones significativas.

Impresión:
Colección líquida adyacente al trayecto de cánula de traqueostomía en la región cervical baja. Los hallazgos descritos en los pulmones, mayores en el LSD, impresionan corresponder a linfangitis carcinomatosa. Extenso derrame pleural bilateral, mayor a izquierda, asociado a atelectasia del LII. Engrosamiento de la pleura parietal izquierda sugerente de compromiso metastasico. Leve derrame pericárdico.